TOMOGRAFÍA COMPUTADA DE TÓRAX
DESCRIPCIÓN DE HALLAZGOS: Adecuado contraste de arteria pulmonar y ramas principales. Dilatación y defecto de lleno parcial para las ramas de los segmentos basal posterior , lateral , medial y anterior del LID, los segmentos medial y lateral del lóbulo medio y segmento basal posterior del LII compatible con trombos. Tronco arterial pulmonar mide 28 mm. Corazón de tamaño no conservado, con una relación VD - VI menor de 1. Grandes vasos mediastínicos sin alteraciones. No se observan linfonodos mediastínicos aumentados de tamaño. Superficies pleurales y pericardio sin alteraciones. Árbol traqueo-bronquial principal permeable. Pulmones adecuadamente insuflados, sin imágenes de condensación ni nódulos mayores a 4 mm Esqueleto torácico sin lesiones traumáticas evidentes. Colelitiasis.
IMPRESIÓN: Tromboembolismo pulmonar segmentario según lo descrito , sin signos de sobrecarga ventricular derecha..